HALLAZGOS: Árbol tráqueo-bronquial principal permeable. Grandes vasos mediastínicos de trayecto y calibre normal. Nódulo de 3 mm en el segmento apicoposterior del lobulo superior izquierdo. Bandas atelectásicas subsegmentarias basales en ambos lóbulos inferiores. No se observa derrame pleural. No se observa linfonodos mediastínicos aumentados de tamaño. Corazón de tamaño normal.
IMPRESIÓN: Atelectasias subsegmentarias basales bilaterales. Pequeño nódulo pulmonar de naturaleza indeterminada.